TC de tórax

Hallazgos:
Árbol traqueo-bronquial principal permeable. Pulmones sin imágenes de condensación ni nódulos mayores de 5 mm. Mínimo enfisema paraseptal. Superficies pleurales y pericárdica sin alteraciones. Corazón de tamaño normal. Grandes vasos mediastínicos de trayecto y calibre normales. Algunas placas calcificadas en el arco aórtico e hipodensas en aorta descendente. No se observa linfonodos mediastínicos aumentados de tamaño. Disminución difusa de densidad del esqueleto torácico, sin lesiones infiltrativas evidentes. En el mediastino anterior, y extendiéndose desde el espacio visceral de la región cervical, se identifica aumento de volumen del lóbulo izquierdo, que desplaza sin infiltrar la tráquea y las estructuras vasculares adyacentes y que contiene algunos nódulos hipoecogénicos de hasta 8 mm en su espesor. No se identifica el lóbulo tiroideo derecho. No se observa linfonodos regionales aumentados de tamaño.

Impresión:
Bocio nodular intratorácico izquierdo. Mínimo enfisema pulmonar. Ateromatosis aórtica.